TC DE TÓRAX

DESCRIPCIÓN DE HALLAZGOS:
Árbol tráqueo-bronquial principal permeable. Grandes vasos mediastínicos de trayecto y calibre normal. Pulmones adecuadamente insuflados. Se identifican bronquiectasias cilíndricas con impactación mucosa en lóbulo medio, lingula y segmento basal posterior izquierdo, asociado a leves cambios de aspecto cicatricial en parénquima pulmonar adyacente. No se observa derrame pleural. No se observa linfonodos mediastínicos aumentados de tamaño. Corazón de tamaño normal.

IMPRESIÓN:
Bronquiectasias en segmentos descritos asociado a impactación mucosa, considerar infeccion por micobacterio atipico en diagnosticos diferenciales.